Tomografía computada de tórax
Hallazgos: Arbol traqueobronquial principal permeable. A nivel del parénquima se observa engrosamiento septal y peribroncovascular bilateral de predominio basal. Se observan algunas bandas atelectásicas. Leve derrame pleural bilateral mayor a derecha, asociado a atelectasias pasivas del parénquima en ambas bases. Nódulo de 4 mm en segmento posterior del lóbulo superior derecho. Nódulo de 3 mm en la periferia del segmento posterior del lóbulo superior derecho. Nódulo de 4 mm en el segmento medial del lóbulo medio. Nódulo de 5 mm subpleural en el segmento superior del lóbulo inferior izquierdo. Nódulo de 5 mm en el segmento superior del lóbulo inferior izquierdo. Adenopatías paratraqueales derechas, izquierdas y subcarinales. Grandes vasos mediastínicos de calibre normal, permeables. Se observa ateromatosis calcificada de aorta torácica con calcificaciones en cayado en origen de sus ramas principales en aorta descendente. Se observa calcificación en origen de coronaria izquierda con calcificación en descendente anterior y circunfleja y en arteria coronaria derecha. Corazón de tamaño normal.
Impresión diagnóstica: Los hallazgos descritos son compatibles con congestión pulmonar. Leve derrame pleural bilateral. Nódulos pulmonares bilaterales de aspecto radiológico inespecífico.